TOMOGRAFÍA COMPUTADA DE TÓRAX

HALLAZGOS:
Árbol traqueo-bronquial principal permeable. Disminución de volumen con opacidades irregulares, vidrio esmerilado y bronquiectasias por tracción en segmento anterior de lóbulo superior derecho de aspecto cicatricial. Banda parenquimatosa con pequeñas calcificaciones en el lóbulo superior izquierdo, de aspecto cicatricial. Nódulo de 5 mm (imagen 166) en segmento superior de lóbulo inferior derecho, sin variaciones respecto a examen previo. No se observa otros nódulos mayores a 4 mm. No se observan imágenes de condensación. Se han resuelto los signos de bronquiolitis del lóbulo inferior derecho. Imágenes aisladas de enfisema paraseptal y centrolobulillar bilaterales. No se observa derrame pleural. Superficies pleurales y pericardio sin alteraciones. Corazón algo aumentado de tamaño. Grandes vasos mediastínicos de trayecto y calibre normales. Placas cálcicas coronarias y aórticas. No se observa linfonodos mediastínicos aumentados de tamaño. Esqueleto torácico sin lesiones traumáticas ni infiltrativas evidentes. Hemidiafragmas discontinuos en su aspecto posterior con ascenso de tejido adiposo.

IMPRESIÓN:
Nódulo pulmonar del lóbulo inferior derecho, de naturaleza indeterminada, sin variaciones. Atelectasia cicatricial parcial del lóbulo superior derecho y cambios cicatriciales en lóbulo superior izquierdo. Ateromatosis aórtica y coronaria.